Informe de TC de tórax
Hallazgos: Árbol traqueo-bronquial principal permeable. Pulmones adecuadamente insuflados, con múltiples nódulos sólidos bilaterales de distribución al azar, de hasta 9 mm. Opacidades en vidrio esmerilado parcheado, parcialmente definidas de predominio basal izquierdo. Opacidad irregular de base pleural en bandas, con halo en vidrio esmerilado en la periferia del segmento basal anterior derecho, de aspecto cicatricial. Corazón de tamaño normal. Leve cantidad de líquido pericárdico. Grandes vasos mediastínicos de trayecto y calibre normales. El tronco de la arteria pulmonar mide 27mm. Calcificaciones parietales aorto-coronarias. Múltiples linfonodos mediastínicos levemente aumentados de tamaño. Adenopatías axilares derechas de hasta 30mm. Incidentalmente se observa una lesión focal, poco definida en cuerpo y cola de páncreas, que altera los contornos de la glándula, asociándose a tenue aumento de la atenuación del tejido adiposo adyacente y múltiples adenopatías retroperitoneales y en ligamento gastrohepático. Nódulo sólido de 14mm, de bordes espiculados en región mamaria derecha. Esqueleto torácico sin lesiones.
Impresión: Nódulos pulmonares sólidos bilaterales, compatibles con implantes secundarios. Adenopatías principalmente axilares derechas. Lesión focal de páncreas de aspecto neoplásico. Se sugiere estudio dirigido. Ateromatosis aorto-coronaria. Nódulo mamario derecho de naturaleza indeterminada.